TC de tórax
Hallazgos: Árbol traqueo-bronquial principal permeable. Pulmones adecuadamente insuflados, sin imágenes de condensación. Se observa múltiples nódulos sólidos, que van desde los 2 a los 25 mm, de distribución azarosa, en ambos campos pulmonares. El de mayor tamaño en el lóbulo superior derecho, peribroncovascular, de bordes lobulados e irregulares, mide 25 mm (Imagen 93/325), no descrito en informe previo. Un nódulo del lóbulo superior derecho, paracisural, que en el informe previo se había descrito de 15 mm, actualmente mide 16 mm. Dos nódulos ubicados en segmento basal posterior del LID de 16 mm (Imagen 265/325) y de 7 mm (Imagen 223/325). En el lóbulo izquierdo el nódulo del segmento anterior del lóbulo superior, informado previamente de 11 mm, actualmente mide 10 mm (Imagen 144/325). No se observa derrame pleural. Pericardio sin alteraciones. Corazón de tamaño normal. Grandes vasos mediastínicos de trayecto y calibre normales. Algunos linfonodos mediastínicos, que no superan los 8 mm. Reservorio para quimioterapia en región pectoral anterior izquierda, conectado a catéter yugular izquierdo, con extremo distal en aurícula derecha. Esqueleto torácico sin lesiones. Nódulo ovalado con densidad de tejido adiposo en el plano adiposo subcutáneo profundo de la región dorsal derecha, de 8 cm, impronta suavemente el plano muscular subyacente, sin comprometerlo.
Impresión: Múltiples nódulos pulmonares compatibles con implantes metastásicos. Los nódulos descritos en el examen previo están de similar tamaño y el nódulo de mayor tamaño del LSD no estaba descrito previamente. Lesión de estirpe lipomatosa subcutánea dorsal derecha, posiblemente lipoma.